TOMOGRAFÍA COMPUTADA DE TÓRAX
DESCRIPCIÓN DE HALLAZGOS: Árbol traqueo-bronquial principal permeable. Ha disminuido de tamaño la masa pulmonar ubicada en la unión de los segmentos basal anterior y lateral del lóbulo inferior derecho, la cual medía 30 mm de diámetro anteroposterior, y actualmente mide 25 mm. Han disminuido de tamaño los múltiples nódulos pulmonares bilaterales visualizados en el estudio anterior p.ej., en el segmento anterior del lóbulo superior derecho y del segmento posterior del lóbulo superior derecho han disminuido de 4 mm a 2 mm (imagen 124 y 169). No se han agregado nuevos nódulos pulmonares. Persisten a cambios post pleurodesis y derrame pleural derecho leve a moderado, de menor cuantía en comparación a estudio previo. No se observa derrame pleural a izquierda. Pericardio sin alteraciones. Corazón de tamaño normal. Grandes vasos mediastínicos de trayecto y calibre normales. Linfonodo axilar derecho de 6 mm, el cual media 9 mm en el estudio previo. No se observa linfonodos mediastínicos aumentados de tamaño. Lesiones osteoblásticas en todos los cuerpos vertebrales dorsales, en múltiples costillas y en esternón, sin cambios significativos. Fractura del aspecto posterior de la 7ma costilla izquierda, sin desplazamiento significativo de los segmentos óseos y con signos de consolidación en evolución. Reservorio de quimioterapia en pared torácica anterior derecha, con extremo del catéter venoso en vena cava superior.
IMPRESIÓN DIAGNÓSTICA: Masa pulmonar derecha y nódulos pulmonares bilaterales presentan disminución de tamaño en comparación a estudio previo. Leve-moderado derrame pleural derecho, de menor cuantía. Múltiples lesiones óseas de aspecto metastásico, sin cambios significativos. Fractura costal posterior izquierda.